Tomografía computada de tórax
Hallazgos: Árbol tráqueo-bronquial principal permeable. Grandes vasos mediastínicos de trayecto y calibre normal. Pulmones bien insuflados, sin sombras de condensación. Persisten pequeños nódulos pulmonares a derecha sin variacion de morfología ni tamaño con respecto a estudio previo. No han aparecido otros nódulos. No se observa derrame pleural. No se observa linfonodos mediastínicos aumentados de tamaño. Corazón de tamaño normal. Remanente de tejido tímico en mediastino anterior, sin cambios de tamaño. Linfonodos axilares normales.
Impresión diagnóstica: Nódulos pulmonares derechos sin cambios al comparar con estudio previo.